TC DE TÓRAX

DESCRIPCIÓN DE HALLAZGOS:
Árbol traqueo bronquial principal permeable. Pequeños nódulos pulmonares derechos, no presentan cambios. Dos opacidades en el lóbulo medio de aspecto atelectásico. No hay evidencias de derrame pleural. Grandes vasos mediastínicos de calibre y trayecto conservado. El tronco de la arteria pulmonar mide 29 mm, la aorta ascendente 35 mm y la aorta descendente 32 mm. Placas de ateroma parietales aórticas y en arteria subclavia izquierda. Corazón de tamaño conservado. No se observa derrame pericárdico. No se observa linfonodos mediastínicos de tamaño aumentado. Las pequeñas imágenes escleróticas del sexto arco costal derecho y el cuarto izquierdo no presentan cambios. No se observa otras lesiones escleróticas ni destructivas en el esqueleto óseo.

IMPRESIÓN:
Pequeños nódulos pulmonares derechos de naturaleza indeterminada, sin cambios respecto a examen previo. Ateromatosis aórtica y de troncos supraaórticos.